INFORME DE TC DE TÓRAX

DESCRIPCIÓN DE HALLAZGOS:
Árbol traqueo-bronquial principal permeable. Opacidades pleuro-pulmones apicales, de aspecto secuelar. Pequeña atelectasia subsegmentaria basal posterior derecha. No se observa focos de condensación. Numerosos nódulos y micronódulos bilaterales, de hasta 5 mm de diámetro, algunos de ellos calcificados, que se observan distribuidos en el parénquima pulmonar, las cisuras y subpleurales en la pared torácica. Predominan en número en las regiones medias y superiores. No se observa derrame pleural ni pericárdico. Corazón de tamaño normal. Grandes vasos mediastínicos de trayecto y calibre conservado. No se observa linfonodos mediastínicos, hiliares ni supraclaviculares aumentados de tamaño. Focos de enostosis en el 3° y 6° arco costal anterior derecho Clips quirúrgicos en lecho vesicular.

IMPRESIÓN DIAGNÓSTICA:
Numerosos nódulos y micronódulos pulmonares bilaterales concordantes con silicosis.